Hallazgos:
Examen técnicamente adecuado con buena opacificación de la arteria pulmonar y sus ramas. No se observa defectos de línea de la arteria pulmonar compatibles con trombos. Tronco de la arteria pulmonar de 26 mm de diámetro. Cámaras cardíacas de tamaño conservados, con relación VD/VI < 1 Restantes vasos mediastínicos de trayecto y calibre conservados, sin alteraciones. No se observa linfonodos mediastínicos aumentado de tamaño. Superficies pleurales y pericardio sin alteraciones. Leve derrame pleural bilateral. Árbol traqueo-bronquial principal permeable. Ascenso de la cúpula diagnóstica derecha. Atelectasia parcial de ambos lóbulos inferiores. Esqueleto torácico sin alteraciones traumáticas ni infiltrativas evidentes. Catéter central yugular derecho con extremo distal en vena cava superior. Burbujas de gas en el espacio peritoneal anterior.

Impresión:
Examen sin evidencias de tromboembolismo pulmonar. Atelectasia parcial de lóbulos inferiores. Leve derrame pleural bilateral. Mínimo neumoperitoneo.